TOMOGRAFÍA COMPUTADA DE TÓRAX
HALLAZGOS: Árbol traqueo-bronquial principal permeable. En comparación con estudio previo se observa estabilidad en el número de nódulos pulmonares conocidos, que muestran disminución discreta de tamaño y del vidrio esmerilado que los margina. El foco de condensación del lóbulo inferior izquierdo de mayor extensión, actualmente muestra mayor compromiso de los segmentos basales anteromedial y lateral, y algo menor en segmento basal posterior. Se ha constituido un nuevo foco de condensación en el segmento basal posterior del lóbulo inferior derecho, marginado por tenue vidrio esmerilado. También ha aparecido un pequeño foco de condensación en el lóbulo medio. Pequeños quiste pulmonares sin cambios. Se han agregado leve derrame pleural izquierdo y mínimo pericárdico. Corazón y grandes vasos mediastínicos sin cambios. Catéter venoso central periférico izquierdo, con extremo distal en vena cava superior. No se observa linfonodos mediastínicos aumentados de tamaño. Los cambios descritos en cuerpo vertebral T4, no han variado significativamente. Resto del estudio sin nuevos hallazgos que consignar.
IMPRESIÓN: Progresión de las imágenes de condensación pulmonar bilateral, observando actualmente aumento del tamaño de los focos de ambos lóbulos inferiores, particularmente a derecha y ha aparecido un nuevo pequeño foco en el lóbulo medio. Estabilidad en número y discreto menor tamaño de los nódulos pulmonares conocidos. Se han agregado leve derrame pleural izquierdo y mínimo pericárdico.